TC DE TÓRAX

ANTECEDENTES:
Insuficiencia respiratoria aguda. Obs sepsis de foco pulmonar.

HALLAZGOS:
Examen realizado en espiración con artefactos de movimiento. Tráquea y bronquios principales permeables. Moderado derrame pleural bilateral, sin signos de organización. Atelectasia pasiva de los lóbulos inferiores en relación al derrame. La atelectasia en el lóbulo inferior izquierdo se asocia a vidrio esmerilado adyacente En el resto del parénquima no se observan focos de condensación. Suturas pulmonares en la base del hemitórax derecho Engrosamiento de septos interlobulillares de contorno bien definido y lisos, más evidente en las regiones anteriores. Catéter venoso de hemodiálisis con extremo en vena cava inferior. Arteria pulmonar aumentada de calibre, mide 32 mm. Aorta torácica de trayecto y calibre conservado. Placas de ateroma en la pared aórtica y en arterias coronarias. No se observan adenopatías mediastínicas o hiliares. Estructura ósea sin lesiones destructivas o infiltrativas.

IMPRESIÓN:
Moderado derrame pleural bilateral asociado a atelectasia en los lóbulos inferiores. La atelectasia en el lóbulo inferior izquierdo podría tener un componente infeccioso sobreagregado. Signos de edema intersticial. Aterosclerosis aórtica y coronaria.